TOMOGRAFÍA COMPUTADA DE TÓRAX

HALLAZGOS:
Tráquea y bronquios principales permeables. Disminución de volumen del lóbulo medio. No se observan focos de condensación ni nódulos pulmonares. Opacidad lineal de aspecto residual en el lóbulo superior izquierdo. Placas pleurales bilaterales de distribución parchada que sugieren una enfermedad por exposición a asbesto. Grandes vasos de configuración y calibre normal. Ateromatosis aórtica y de arteria coronarias. Corazón de tamaño conservados. No se observan linfonodos mediastínicos o hiliares aumentados de tamaño. Glándulas supra renales normales. Hernia hiatal por deslizamiento.

IMPRESIÓN:
Leve disminución de volumen del lóbulo medio. Placas pleurales bilaterales compatibles con enfermedad pleural, relacionada con exposición a asbesto. Ateromatosis aórtica y de arterias coronarias. Hernia hiatal por deslizamiento.